TC de tórax
Descripción de hallazgos: Tráquea y bronquios fuentes permeables, de calibre conservado. Parénquima pulmonar sin imágenes de condensación. No se observan nódulos sospechosos ni tampoco se han agregado nuevos nódulos pulmonares. Opacidades nodulares menores de 3 mm de morfología poligonal , a modo de ejemplo en el segmento lateral del lóbulo medio (imagen 180), en lóbulo superior derecho (imagen 131), en língula (imagen 201), que pueden corresponder a linfonodos intrapulmonares, sin cambios. Superficies pleurales y pericardio sin alteraciones. Corazón de tamaño normal. Grandes vasos mediastínicos de calibre y trayecto normales. No se observa linfonodos mediastínicos mayores de 10 mm. Pequeño linfonodo paracardíaco derecho de 4 mm, sin cambios. Esqueleto torácico sin lesiones óseas destructivas evidentes.
Impresión: Estudio torácico sin evidencia de diseminación de primario conocido.